Informe de TC de tórax

Descripción de hallazgos:
Árbol traqueobronquial principal permeable. No se observan focos de condensación. No se identifican nódulos pulmonares mayores de 5 mm ni han aparecido nuevos nódulos. Los pequeños nódulos en el segmento basal anterior del LID (imagen 163) y basal lateral del LII, no muestran variación significativa de tamaño, muestran morfología poligonal y pueden corresponder a linfonodos intrapulmonares. No se observa derrame pleural ni engrosamientos pleurales. Grandes vasos mediastínicos de calibre habitual. Como variante anatómica la carótida común izquierda nace del tronco braquiocefálico derecho. Finas placas calcificadas en arterias subclavias, aorta y vasos coronarias. Corazón de tamaño normal, sin derrame pericárdico. No se observan linfonodos mediastínicos aumentados de tamaño. Leve aumento difuso de la glándula tiroides. Esqueleto torácico sin lesiones de aspecto agresivo. Cambios degenerativos en columna dorsolumbar.

Impresión:
Pequeños nódulos pulmonares inespecíficos estables, que de no mediar antecedentes clínicos de riesgo, por criterio de tamaño no requieren mayor seguimiento. Ateromatosis aortocoronaria. Bocio.